TOMOGRAFÍA COMPUTADA DE TÓRAX

HALLAZGOS:
Árbol traqueobronquial principal permeable. Nódulo parcialmente calcificado de 3 x 5 mm en lóbulo superior derecho (imagen 111) sin cambios. No observo nuevos nódulos pulmonares. Superficies pleurales, pericardio sin alteraciones. Corazón y grandes vasos mediastino de calibre y trayecto normal, no observo adenopatías mediastínicas. No se demostró lesiones óseas destructivas.

IMPRESIÓN:
Sin evidencia de diseminación torácica. Nódulo pulmonar con características de nódulo benigno, estable.